Hallazgos:
Secreciones traqueobronquiales. Parénquima pulmonar sin imágenes de condensación ni nódulos sospechosos. Opacidad nodular benigna en el lóbulo medio y otro en el lóbulo superior izquierdo. Superficies pleurales y pericardio sin alteraciones. Corazón de tamaño normal. Grandes vasos mediastínicos de trayecto y calibre normales. Calcificación del ligamento arteriovenoso. Placa de ateroma calcificada en el origen de la subclavia izquierda, que no obstruye significativamente su lumen. No se observa linfonodos mediastínicos aumentados de tamaño. No se aprecia lesiones óseas traumáticas ni destructivas.

Impresión diagnóstica:
Sin hallazgos sugerentes de diseminación en el tórax.